Tomografía computada de tórax

Hallazgos:
Bronquiectasias varicosas en el segmento posterior del lóbulo superior derecho, segmento superior del lóbulo inferior derecho, asociado a la presencia de tapones mucosos. Lesión de aspecto cicatricial en el ápice derecho. No se observan imágenes de condensación. Finas bandas atelectásicas bibasales. Placas calcificadas en pleura parietal diafragmática y posterior de ambos lóbulos inferiores. No se observa derrame pleural ni pericárdico. Corazón de tamaño normal. Grandes vasos mediastínicos de trayecto y calibre normales. Ateromatosis del arco aórtico y aorta descendente. No se observan linfonodos mediastínicos aumentados de tamaño. Nódulo hipodenso tiroideo izquierdo de 7 mm. Esqueleto torácico sin lesiones. Fracturas costales no desplazadas del tercer al séptimo arcos costales anteriores izquierdos.

Impresión:
Fracturas costales anteriores izquierdas no desplazadas. Enfermedad la vía aérea caracterizada por bronquiectasias varicosas y tapones mucosos de predominio a derecha. Placas pleurales parietales que puede estar en el contexto de exposición a asbesto. Ateromatosis aórtica.